Descripción de hallazgos: Árbol traqueo-bronquial principal permeable. Pulmones adecuadamente insuflados, sin imágenes de condensación ni nódulos mayores de 6 mm Opacidades en vidrio esmerilado periféricas bilaterales, de predominio en zona medias, con algunas bronquiolectasias por tracción, principalmente en el segmento superior del lóbulo inferior izquierdo. No hay panalización ni tampoco gradiente apico-basal de las alteraciones descritas. Cambios quirúrgicos en el pulmón derecho. Superficies pleurales y pericardio sin alteraciones. Corazón de tamaño normal. Grandes vasos mediastínicos de trayecto y calibre normales. Dilatación arteriolar en los lóbulos inferiores, con calibre mayor que su bronquio acompañante, que alcanzan la superficie pleural. No se observan linfonodos mediastínicos aumentados de tamaño. Esqueleto torácico sin lesiones. En los cortes de abdomen se identifica hígado de contornos nodulares, con aumento relativo del tamaño del segmento lateral izquierdo y lóbulo caudado asociado esplenomegalia, hallazgos compatibles con daño hepático crónico asociado a hipertensión portal.
Impresión diagnóstica: Enfermedad pulmonar difusa con signos incipientes de fibrosis, en el contexto de patología conocida ( NSIP). Dilatación arteriolar en los lóbulos inferiores que sugiere un síndrome hepatopulmonar. Signos de daño hepático crónico asociado a hipertensión portal.